Informe de TC de tórax
Antecedentes clínicos: CA de próstata.
Hallazgos: Tráquea y bronquio principal permeable. No se observan adenopatías hiliares ni mediastínicas. Grandes vasos mediastínicos de trayecto y calibre normales. Ateromatosis cálcica aórtica y coronaria. Cámaras cardíaca de tamaño normal. Pericardio fino. Pequeños nódulos pulmonares calcificados bilaterales de aspecto benigno. Nódulo sólido de 3 mm en el lóbulo superior izquierdo inespecífico (imagen 93). Fenomenos degenerativos en columna dorsal.
Impresión diagnóstica: Ateromatosis aórtica y coronaria. Pequeño nódulo inespecífico en el lóbulo superior izquierdo.